TOMOGRAFÍA COMPUTADA DE TÓRAX

HALLAZGOS:
Examen limitado por artefacto por movimiento respiratorio y adquisición en espiración. Árbol traqueo-bronquial principal permeable. Atelectasias basales bilaterales. Moderado derrame pleural bilateral, sin loculaciones, algo mayor a derecha. Opacidades en vidrio esmerilado parcheadas peribroncovasculares, asociadas a bandas parenquimatosas, pequeños focos de relleno alveolar. También se observa algunas opacidades reticulares y bronquiolectasias por tracción en la base derecha. Corazón aumentado de tamaño a expensas de las aurículas. Marcapasos pectoral derecho con electrodos de estimulación miocárdica en aurícula y ventrículo derechos. Grandes vasos mediastínicos de trayecto y calibre normales. No se observan linfonodos mediastínicos mayores de 10 mm en su eje menor. Esqueleto torácico sin lesiones traumáticas ni infiltrativas evidentes. Catéter venoso central subclavio izquierdo con su extremo distal en vena cava superior.

IMPRESIÓN:
Moderado derrame pleural bilateral. Focos de relleno alveolar y vidrio esmerilado peribroncovasculares, que pueden ser de origen inflamatorio o residual. Signos de enfermedad pulmonar intersticial.